Tomografía computada de tórax

Hallazgos:
Árbol tráqueo-bronquial principal permeable. Grandes vasos mediastínicos de trayecto y calibre normal. Moderado derrame pleural bilateral de mayor cuantía a izquierda, asociado a condensaciones atelectásicas bibasales. Adenopatias confluentes subcarinales, paraaortica y paravertebral derecha asociada a extensa masa de partes blandas hipodensa paravertebral toraco abdominal, asociada a signos de invasión de cuerpos vertebrales D8,D10 y D12, y varios arcos costales posteriores. Corazón de tamaño normal.

Impresión:
Extensa masa paravertebral asociada a adenopatías mediastínicas, compatible con trastorno linfoproliferativo. Invasión osea vertebral y costal. Moderado derrame pleural bilateral de predominio izquierdo asociado a condensaciones atelectasicas bibasales.